Tomografía computada de tórax

Hallazgos:
Árbol traqueo- bronquial principal permeable. Pequeño divertículo traqueal de 2 mm. No se observa imágenes de condensación. Pequeñas calcificaciones periféricas y basales posteriores derechas, inespecíficas. Pequeño nódulo de 2 mm en segmento apicoposterior del lóbulo superior izquierdo (imagen 71). Superficies pleurales y pericardio sin alteraciones. Corazón de tamaño normal. Calcificación de arterias coronarias. Grandes vasos mediastínicos de trayecto y calibre normales. No se observa linfonodos mediastínicos aumentados de tamaño. Esqueleto torácico sin lesiones traumáticas ni destructivas.

Impresión:
Nódulo pulmonar izquierdo de naturaleza indeterminada. Ateromatosis arterias coronarias.